TOMOGRAFÍA COMPUTADA DE TÓRAX

HALLAZGOS:
Tráquea y bronquios principales permeables. Extensas áreas de opacidad en vidrio esmerilado y algunos focos de condensación de distribución periférica y mayores en bases. El vidrio esmerilado predomina en LLSS y los focos de condensación en lóbulos inferiores. Se asocia a engrosamiento de los septos en las bases. No se aprecia derrame pleural. Corazón de tamaño normal. Sin derrame pericárdico. Aorta torácica de calibre normal, con finos calcificaciones en el arco. Tronco de la arteria pulmonar mide 31mm. No se observa linfonodos mediastínicos mayores de 10 mm. Esqueleto torácico sin lesiones infiltrativas ni traumáticas evidentes. Aumento difuso de la densidad hepática.

IMPRESIÓN:
Hallazgos descritos altamente sospechosos de Neumonía Covid 19. Leve ateromatosis aórtica. Esteatosis hepática.